Tomografía computada de tórax
Descripción de hallazgos: Árbol traqueobronquial principal de calibre conservado y permeable. No se observan masas pulmonares ni focos de condensación. El nódulo pulmonar descrito en el segmento lateral del lóbulo inferior derecho se encuentra sin cambios. No se observa la aparición de nuevos nódulos pulmonares. Aorta torácica, tronco de arteria pulmonar y troncos arteriales supraaórticos de calibres normales y permeables. Corazón de tamaño normal, sin derrame pericárdico. No se observan adenopatías mediastínicas.
Impresión diagnóstica: Nódulo pulmonar derecho de aspecto benigno (estable en tamaño por mas de 2 años).